Informe de TC de tórax
Descripción de hallazgos: Árbol tráqueo-bronquial principal permeable, con algunas secreciones en el bronquio fuente derecho. Múltiples opacidades en vidrio esmerilado, parchadas, más evidentes en ambos lóbulos inferiores, asociado a opacidades centrolobulillares, algunas con morfología en "árbol en brote", y pequeños focos de condensación , hallazgos sugerentes de etiología inflamatorio-infecciosa. Bandas atelectásicas bibasales. Trazas de enfisema en lóbulos superiores, y múltiples espacios quísticos confluentes en el lóbulo medio que pueden corresponder a manifestación atípica de enfisema. Superficies pleurales y pericardio sin alteraciones. Corazón de tamaño normal. Grandes vasos mediastínicos de calibre y trayecto normales. En este estudio sin contraste no se demostró adenopatías hiliares ni mediastínicas. Esqueleto torácico sin lesiones de carácter destructivo. En cortes de abdomen superior se identifica una lesión focal hipodensa hepática, no caracterizable en este estudio. Suturas metálicas en la unión esofagoyeyunal.
Impresión diagnóstica: Hallazgos sugerente de proceso inflamatorio - Infeccioso de predominio basal, plantea fenómenos de aspiración. Leve enfisema pulmonar.